Informe de TC de tórax

Hallazgos:
Árbol traqueo bronquial principal permeable. Parénquima pulmonar con áreas de enfisema centrolobulillar de predominio en lóbulos superiores. Condensación con componente atelectásico asociado a leve derrame pleural basal izquierdo. Nódulo pulmonar de 5 mm en segmento superior de LID. Grandes vasos mediastinicos de calibre normal. Corazon de tamaño normal. Pericardio sin alteraciones. No se observan linfonodos mediastinicos mayores a 10 mm. Fractura arco posterior de novena costilla izquierda, sin caracteristicas de patología osea basal.

Impresión:
Fractura de novena costilla izquierda, sin caracteristicas de patologia osea de base. Condensacion asociado a leve derrame pleural izquierdo. Enfisema leve, nodulo indeterminado del LID.